Hallazgos: Examen limitado parcialmente por artefacto de movimiento respiratorio hacia las bases. Vía aérea central permeable. Extenso enfisema paraseptal sustancial, de predominio periférico y algo mayor en lóbulos inferiores, con múltiples bulas de hasta 60 mm de diámetro, que han aumentado en tamaño y número respecto al estudio previo, asociando distorsión de la arquitectura pulmonar, siendo más apreciable hacia las bases. También se observa un mayor compromiso intersticial determinado por retículo subpleural asociado a vidrio esmerilado y bronquiectasias por tracción de predominio bibasal, No se observan imágenes de condensación ni nódulos sospechosos. Tronco arterial pulmonar dilatado, mide 34 mm. Aorta ascendente dilatada, mide 42 mm de diámetro. Ateromatosis calcificada aórtica. Calcificaciones en raíz aórtica. Restantes vasos mediastínicos de calibre conservado. Corazón aumentado de tamaño. Ateromatosis calcificada de vasos coronarios. No se identifica derrame pericárdico. Adenopatías paratraqueales inferiores, a derecha de 16 mm. Esqueleto torácico sin lesiones traumáticas ni infiltrativas. Hernia hiatal. Clips quirúrgicos en lecho vesicular. Dilataciones varicosas perigástricas.
Impresión: Enfisema pulmonar y signos de enfermedad pulmonar intersticial difusa, con patrón indeterminado para UIP. Dilatación del tronco de la arteria pulmonar, que pudiera traducir hipertensión pulmonar. Cardiomegalia. Dilatación de la aorta ascendente y ateromatosis aortocoronario. Adenopatías paratraqueales inferiores. Hernia hiatal.